Tomografía computada de tórax

Hallazgos:
Hematoma intramural aórtico que se origina inmediatamente distal a la emergencia el tronco coronario izquierdo, se extiende a la porción abdominal hasta la emergencia de la arteria renal derecha, desde donde aparece flap de disección. Diámetro máximo en la aorta ascendente de 47mm. Origen de las arterias coronarias y vasos supraaórticos permeables, de calibre normal. En el espesor del hematoma intramural aórtico se observa dos pequeñas lagunas medio de contraste, una a nivel del arco aórtico distal y otra en la aorta descendente supradiafragmática. El tronco de la arteria pulmonar mide 28 mm. Ateromatosis aórtica. Corazón de tamaño normal. No se observa derrame pericárdico. No se identifica derrame pleural. Vía aérea principal permeable. Trazas de enfisema centroacinar. Enfisema paraseptal leve. Opacidades en vidrio esmerilado en el segmento posterior del LSD y basales bilaterales, posiblemente secundarias a hipoventilación. En los segmentos posterior del LSD apicoposterior del lóbulo superior izquierdo y língular inferior se observa nódulos centrolobulillares y algunas densidades en vidrio esmerilado. Pequeña opacidad alveolar del segmento basal lateral del lóbulo inferior izquierdo, que puede corresponder a atelectasia. No se observa nódulos sospechosos. Adenopatía hiliar izquierda de 11 mm. Esqueleto torácico sin lesiones traumáticas ni destructivas. Ascenso de la unión esofagogástrica hacia el tórax a través de una hernia hiatal de aproximadamente 25 mm.

Impresión:
Hematoma intramural de aorta toracoabdominal Standford A, según lo descrito. Ateromatosis aórtica. Enfisema pulmonar leve. Signos de bronquiolitis infecciosa en lóbulos superiores. Adenopatía hiliar izquierda. Pequeña hernia hiatal.